TC DE TÓRAX

HALLAZGOS:
Tráquea y bronquios principales permeables. No se observa neumotórax ni derrame pleural. No se observa foco de contusión pulmonar. Corazón de tamaño normal. Pericardio fino. Grandes vasos mediastínicos de trayecto y calibre normales Remanente tímico en mediastino anterior. No se observa hematoma mediastínico. No se observa lesión ósea.

IMPRESIÓN DIAGNÓSTICA:
Sin hallazgos patológicos significativos.